Tomografía computada de tórax

Descripción de hallazgos:
Se logra adecuado contraste a nivel de arteria pulmonar y ramas segmentarias. se observan defecto de llene sugerente de trombo en rama arteria basal lateral del lobulo inferior izquierdo. Arteria pulmonar a nivel de la bifurcación de calibre normal. Cámaras cardiacas de tamaño normal, sin desviación de septo y con relación VD/VI menor a 1. Árbol tráqueo-bronquial principal permeable. Grandes vasos mediastínicos de trayecto y calibre normal. Pulmones bien insuflados, sin imágenes de condensación ni nódulos. No se observa derrame pleural. No se observa linfonodos mediastínicos aumentados de tamaño. Aumento de volumen de ambos lobulos tiroideos mayor a izquierda.

Impresión:
Tromboembolismo pulmonar rama segmentaria basal lateral lóbulo inferior izquierdo.